HALLAZGOS: Árbol traqueo bronquial principal permeable. Pulmones sin imágenes de condensación. Persiste el nódulo pulmonar de 2 mm en el lóbulo inferior derecho (imagen 169). No han aparecido nuevos nódulos. Superficies pleurales y pericardio sin alteraciones. Corazón de tamaño normal. Grandes vasos mediastínicos de trayecto y calibre normales. No se observa defectos de llene compatibles con trombos en las arterias principales. Linfonodos mediastínicos de baja densidad subcarinales y retrocrurales derechos de hasta 12 mm, no evidentes en examen basal de enero de 2017. Esqueleto torácico sin lesiones traumáticas ni infiltrativas evidentes.
IMPRESIÓN: Adenopatías subcarinal y retrocrurales derechas. Pequeño nódulo pulmonar derecho, sin cambios respecto a estudio previo.